Tomografía computada de tórax
Hallazgos: Árbol traqueobronquial principal permeable. Pequeño nódulo sólido en el segmento anterior del lóbulo superior derecho, de 4 mm (imagen 137). No se identifican imágenes de condensación. No se observa derrame pleural ni pericárdico. Pequeña adenopatía prevascular de 7 mm. No observo otras adenopatías mediastínicas ni hiliares. Grandes vasos mediastínicos de trayecto y calibre normal. Corazón de tamaño normal. No se identifican lesiones óseas traumáticas ni destructivas en el esqueleto torácico.
Impresión: Pequeño nódulo sólido en lóbulo superior derecho, de naturaleza indeterminada.